TC de tórax
Descripción de hallazgos: Árbol tráqueo-bronquial principal permeable. Leve enfisema centrolobulillar en ambos lóbulos superiores. Grandes vasos mediastínicos de trayecto normal. Calcificaciones parietales de la aorta, troncos supraaórticos y arterias coronarias. La arteria pulmonar principal mide 29 mm El nódulo del segmento apicoposterior del LSI ha disminuido de tamaño, actualmente mide 9 mm (control anterior 13 mm). No se identifican nuevos nódulos. Banda atelectásica basal derecha. Las adenopatías intrapulmonares, hiliares izquierdas, mediastìnicas y axilares descritas en examen anterior, han disminuido considerablemente de tamaño, la de mayor tamaño mide hasta 9 mm. No se identifica derrame pleural ni pericárdico. Corazón de tamaño normal. Reservorio de quimioterapia en región pectoral derecha, con extremo distal en aurícula derecha.
Impresión diagnóstica: Nódulo pulmonar izquierdo de menor tamaño que estudio previo. Disminución de tamaño de adenopatías hiliares, mediastinicas y axilares descritas en examen anterior. Leve enfisema pulmonar. Ateromatosis aórtica, de troncos supraaorticos y arterias coronarias.